Informe de TC de tórax
Hallazgos: Árbol traqueo-bronquial principal permeable. Leves bronquiectasias de la língula por tracción. Pulmones sin imágenes de condensación ni nódulos sospechosos. Bandas atelectásicas de la língula, inespecíficas. Nódulo triangular subpleural del LID de 5 mm (img 151) con características de linfonodo típico. Superficies pleurales y pericardio sin alteraciones. Corazón de tamaño normal. Grandes vasos mediastínicos de calibre y trayecto normales. Ateromatosis cálcica de la aorta y coronarias. No se observa linfonodos mediastínicos mayores de 10 mm. Espondilosis dorsal, cambios degenerativos de las articulaciones esternoclaviculares. Esqueleto torácico sin lesiones traumáticas ni infiltrativas.
Impresión: Examen sin hallazgos sugerentes de diseminación torácica. Ateromatosis cálcica aortocoronaria.